Tomografía computada de tórax
Hallazgos: Árbol traqueo-bronquial principal permeable, con morfología de la tráquea en vaina de sable y calcificación parcial de sus anillos. Leve dilatación bronquial cilíndrica bibasal. Se identifican escasas imágenes quísticas bibasales simétricas, asociado a bronquiectasias por tracción. No se identifican imágenes de condensación ni nódulos sospechosos. No se identifica derrame pleural ni neumotórax. Corazón de tamaño normal. No se identifica derrame pericárdico. Grandes vasos mediastínicos de trayecto y calibre normales. Ateromatosis aórtica parcialmente calcificada. No se observan linfonodos mediastínicos aumentados de tamaño. Espondilosis dorsal baja. No se identifican lesiones óseas traumáticas ni traumáticas.
Impresión diagnóstica: Examen sin evidencias de diseminación torácica. Cambios fibróticos bibasales inespecíficos.